TC DE TÓRAX
DESCRIPCIÓN DE HALLAZGOS: Tubo endotraqueal en posición adecuada. Tráquea y bronquios principales permeables. Contraste adecuado de la arteria pulmonar y sus ramas. No se observa defecto de llene sugerente de trombo. Catéter de arteria pulmonar insinuándose en rama interlobar derecha. Derrame pleural izquierdo de moderada cuantía con atelectasia global del lóbulo inferior izquierdo. Condensación del segmento basal posterior y lateral del lóbulo inferior derecho. Drenajes pleurales y drenaje mediastínico. Pequeño neumotórax laminar bilateral. Cambios post quirúrgicos en mediastino anterior. Reemplazo de aorta ascendente con prótesis valvulada. Disección hacia aorta descendente con extensión del falso lumen en vasos supraaórticos, los cuales se observan permeables. Pequeño pseudo aneurisma de la arteria subclavia derecha, con clips metálicos en esa zona y una pequeña colección adyacente con burbujas de gas en su espesor de aproximadamente 3 cm de diámetro Enfisema partes blandas en la pared torácica.